Informe de TC de tórax
Descripción de hallazgos: Examen técnicamente adecuado, con buena opacificación de la arteria pulmonar y sus ramas. No se observa defectos de llene en el árbol arterial pulmonar compatibles con trombos. Tronco de la arteria pulmonar de 23 mm de diámetro. Cámaras cardiacas de tamaño conservado, con relación VD/VI < 1. Calcificación del anillo mitral. Disminución del calibre de las venas yugular interna, subclavia y tronco braquiocefálico izquierdos sin cambios, con colaterales venosas en la pared torácica. Restantes vasos mediastínicos de trayecto y calibre normales. Placas de ateroma calcificadas en aorta, vasos supraaórticos y coronarias. No se observa linfonodos mediastínicos aumentados de tamaño. Superficies pleurales y pericardio sin alteraciones. Árbol traqueo-bronquial principal permeable. Ascenso del hemidiafragma izquierdo. Pulmones sin imágenes de condensación ni nódulos sospechosos. Nódulo calcificado pulmonar izquierdo de 6 mm, benigno. Persiste tenue vidrio esmerilado bilateral con algunas bronquielectasias por tracción, sin panal y tenue patrón en mosaico, sin cambios. Pequeña hernia hiatal por deslizamiento y hernia diafragmática posterior derecha, sin cambios. Aplastamiento vertebral de T6 y L1 y deformidad del tercio proximal del cuerpo esternal de aspecto postraumático, sin variaciones. Fracturas costales con signos de consolidación del 7° arco izquierdo y no consolidada del 9° arco izquierdo. Secuelas de fracturas costales derechas.
Impresión: Examen sin evidencias de tromboembolismo pulmonar. Signos de trombosis venosa crónica yugular, subclavia y de tronco braquiocefálico izquierdos, sin cambios. Fracturas costales izquierdas no presentes en examen previo. Resto del examen sin cambios.